Informe de TC de tórax
Hallazgos: Arteria pulmonar adecuadamente contrastada, de calibre normal ( 17 mm) , alcanza una densidad de 350 UH. No se observan defectos de llene sugerentes de trombo-embolismo pulmonar. Corazón de tamaño normal. Aorta permeable de calibre normal. No se observan adenopatías mediastínicas. Tráquea y bronquios principales permeables. Se observan áreas en vidrio esmerilado en el lóbulo superior izquierdo y lóbulo medio derecho, asociado a condensaciones atelectásicas de ambos lóbulos inferiores. No se observa derrame pleural.
Impresión: Examen negativo para trombo-embolismo pulmonar. Opacidades en vidrio esmerilado bilaterales y condensaciones bibasales que sugieren cuadro infeccioso.